TC DE TÓRAX

ANTECEDENTES:
Tumor maligno de la mama, dolor epigástrico y baja de peso. No se dispone exámenes para comparar.

DESCRIPCIÓN DE HALLAZGOS:
Tráquea y bronquios principales de calibre normal, permeables. Bandas parenquimatosas en lóbulo superior izquierdo y en lóbulo medio. No se observa nódulos pulmonares sospechosos ni focos de condensación. Superficie pleural lisa, sin derrame. Corazón de tamaño normal. Arteria pulmonar de calibre conservado. Aorta de calibre y trayecto normales. Cambios postquirúrgicos mastectomía izquierda. No se observa adenopatías mediastínicas, hiliares ni axilares. Nódulo calcificado en lóbulo tiroideo izquierdo de 7 mm. Compromiso osteolítico del primer arco costal izquierdo. Imagen osteolítica de bordes escleróticos en la plataforma superior de T12, con leve disminución de altura de este nivel. Fusión de cuerpos vertebrales cervicales inferiores.

IMPRESIÓN DIAGNÓSTICA:
Lesiones osteolíticas del primer arco costal izquierdo y del cuerpo vertebral T12, pudieran ser de origen secundario. Nódulo tiroideo izquierdo.